TC de tórax
Hallazgos: Tráquea y bronquios principales permeables. Leve engrosamiento de paredes bronquiales. Parénquima: Aumento de atenuación en vidrio esmerilado, retículo y pequeñas opacidades nodulares bilaterales mal delimitadas, periféricas. Se asocian a imágenes quísticas bilaterales, algunas de ellas de paredes bien delimitadas, que en las regiones superiores se confunden con enfisema. Las lesiones quísticas son morfología levemente irregular, los mayores de ellos ovalados sin evidente presencia de arteria centrolobulillar. En la base pulmonar derecha han aparecido tres focos de relleno alveolar periféricos. Dilatación de arterias segmentarias bilateral. Pleura normal. Aorta torácica de trayecto y calibre conservado. Aumento de calibre de la arteria pulmonar, mide 38 mm. La relación aorta y arteria pulmonar es mayor de 1. Leve a moderado derrame pericárdico. Corazón con prominencia de las cavidades derechas. Linfonodos mediastínicos de tamaño normal. Esófago sin lesiones. Estructura ósea: Cambios degenerativos de columna. Pared torácica sin lesiones.
Impresión diagnóstica: Compromiso pulmonar en vidrio esmerilado asociado a quistes. Habiéndose descartado una infección por germen oportunista y VIH, en el diagnóstico diferencial se podría mencionar una enfermedad pulmonar relacionada al tabaco tipo histiocitosis y eventualmente una enfermedad autoinmune, dado los signos de hipertensión pulmonar. Pequeños focos de relleno alveolar de aspecto inflamatorio en la base derecha.